Descripción de hallazgos: Árbol tráqueo-bronquial principal permeable. Grandes vasos mediastínicos de trayecto y calibre normal. Pulmones bien insuflados, sin sombras de condensación. Nódulo de 7 mm de diámetro con atenuación en vidrio esmerilado en el segmento superior del lobulo inferior derecho. Nódulo calcificado de 3 mm de diámetro en el segmento apicoposterior del lobulo superior izquierdo. No se observa derrame pleural. No se observa linfonodos mediastínicos aumentados de tamaño. Corazón de tamaño normal.
Impresión: Nodulo pulmonar calcificado de aspecto benigno. Nodulo pulmonar de naturaleza indeterminada en el segmento superior del lobulo inferior derecho. Se sugiere controlar.